TC de tórax

Descripción de hallazgos:
Artefacto de movimiento respiratorio en las bases. Vía aérea central permeable. Leve engrosamiento de las paredes bronquiales, algunos tapones mucosos en la vía aérea distal. Tenues opacidades en vidrio esmerilado parcheadas, de predominio periférico en lóbulos superiores y peribroncovascular en los segmentos superiores de los lóbulos inferiores. Nódulo espiculado de 13 mm en el segmento posterior del lóbulo superior derecho, con broncograma aéreo, retrae la cisura mayor (imagen 182/ serie 1). Otro nódulo sólido en el mismo lóbulo, también en contacto con la cisura, de 9 mm (202). Nódulo sólido de 8 mm en la periferia del segmento anterior del lóbulo superior izquierdo (imagen 186/serie 2). Nódulo calcificado 3 mm en el lóbulo superior derecho, benigno. Enfisema pulmonar centroacinar confluente y paraseptal leve.. No se observa derrame pleural. Adherencia pleural basal izquierda. Corazón de tamaño normal. Ateromatosis coronaria. Stent en arteria circunfleja. Derrame pericárdico de escasa cuantía. Grandes vasos mediastínicos de calibre normal. Ateromatosis aórtica y de troncos arteriales supraaórticos. No se observan linfonodos mediastínicos aumentado de tamaño. Leve aumento de la atenuación del tejido adiposo de la región axilar izquierdo, inespecífico. Esqueleto torácico sin lesiones de aspecto agresivo. Cambios degenerativos de la columna dorsal.

Impresión:
Vidrio esmerilado pulmonar bilateral, con patrón inespecífico para neumonía COVID-19, por lo que se debe considerar éste y otros diagnósticos diferenciales; dados los antecedentes, pudiera reflejar la evolución de una neumonía viral. Nódulo pulmonar de aspecto sospechoso en el lóbulo superior derecho y nódulos sólidos en lóbulos superiores, de naturaleza indeterminada. Enfisema pulmonar. Mínimo derrame pericárdico. Ateromatosis aortocoronaria.